HALLAZGOS:
No se observan defectos de llene en el árbol arterial pulmonar compatibles con trombos. Tronco de la arteria pulmonar de 25 mm de diámetro. Aumento de tamaño del ventrículo derecho, con relación VD/VI > 1. Se observa un dispositivo tipo Amplatzer en el septo interauricular. Grandes vasos mediastínicos sin alteraciones. No se observan linfonodos mediastínicos aumentados de tamaño. Superficies pleurales y pericardio sin alteraciones. Árbol traqueo-bronquial principal permeable. Pulmones adecuadamente insuflados, sin imágenes de condensación. Se observa un nódulo subsólido de 5mm en el segmento superior del LII (imagen 112/301). Esqueleto torácico sin lesiones traumáticas ni infiltrativas evidentes.

IMPRESIÓN DIAGNÓSTICA:
Examen sin evidencias de tromboembolismo pulmonar. Pequeño nódulo subsólido en el LII. Leve dilatación del ventrículo derecho.